TC de tórax
Descripción de hallazgos: Volúmenes pulmonares conservados. No se observan imágenes de condensación ni derrame en este estudio. Nódulo de 4 mm en el segmento apical del LSD Arbol traqueobronquial permeable y de calibre normal. Grandes vasos del mediastino de trayecto y calibre normal. No observo adenopatías mediastínicas. Corazón de tamaño normal, no hay derrame pericárdico.
Impresión diagnóstica: Pequeño nódulo pulmonar en el lóbulo superior derecho de naturaleza indeterminada.